TC de tórax

Descripción de hallazgos:
Tráquea y bronquios principales permeables, de calibre y trayecto conservados. Grandes vasos mediastínicos de calibre y trayecto normal. Placas de ateroma calcificado a nivel del cayado aórtico, subclavia derecha y aorta descendente. La aorta ascendente mide 36 mm, la aorta descendente mide 24 mm. El tronco de la arteria pulmonar mide 27 mm. No se observan linfonodos mediastínicos aumentados de tamaño. Corazón de tamaño normal. No se observa derrame pericárdico. No se observan focos de condensación. Nódulo de 6 mm en el segmento lateral del lóbulo medio. No se observa derrame pleural ni neumotórax. Pequeño nódulo tiroídeo derecho de 10 mm que debe ser estudiado en forma dirigida. El examen en ventana ósea muestra cambios degenerativos multisegmentarios.

Impresión:
Ateromatosis cálcica de aorta y arteria subclavia derecha. Nódulo pulmonar derecho de naturaleza indeterminada. Nódulo tiroideo derecho que debe ser estudiado en forma dirigida.